Tomografía computada de tórax

Hallazgos:
Examen técnicamente adecuado, con buena opacificación de la arteria pulmonar y sus ramas. No se identifican defectos de llenado compatible con trombos. Tronco arteria pulmonar de calibre normal, mide 25 mm. Cavidades cardíacas de tamaño normal, sin desviación del septo y con relación VD/VI menor a 1. No se observa derrame pericárdico. Aorta de calibre normal. Árbol traqueobronquial principal permeable. Cambios postquirúrgicos de apicectomía derecha y en el segmento lateral del lóbulo medio. No se observan imágenes de condensación. Nódulo de 4 mm en el segmento lateral del lóbulo medio, sin cambios (imagen 169). Pequeño neumotórax derecho loculado en relación a la cisura mayor, de aproximadamente 25 x 17 mm, de mayor tamaño que en estudio previo. Se ha resuelto el derrame pleural derecho. No se observan linfonodos mediastínicos ni hiliares aumentadas tamaño. Esqueleto torácico sin lesiones de aspecto agresivo.

Impresión:
Examen sin evidencia de tromboembolismo pulmonar. Pequeño nódulo pulmonar derecho, sin cambios. Leve neumotórax residual cisural derecho.